Tomografía computada de tórax

Hallazgos:
Vía aérea principal permeable. No se observan focos de condensación ni nódulos pulmonares sospechosos. Tenues opacidades reticulares en base del pulmón derecho, inespecíficas. Superficie pleural sin alteraciones. No se observa derrame pericárdico. Grandes vasos mediastínicos de trayecto y calibre conservado. Corazón de tamaño normal. No se observan linfonodos mediastínicos ni axilares aumentados de tamaño. Esqueleto torácico sin lesiones traumáticas ni infiltrativas evidentes. Imágenes hiperdensas en ambas cabezas humerales, con el aspecto de focos de enostosis. Tiroides con nódulos hipodensos de hasta 5 mm.

Impresión:
Examen sin evidencia de enfermedad neoplásica intratorácica. Pequeños nódulos tiroideos.